HALLAZGOS: Árbol traqueo-bronquial principal permeable. Pulmones adecuadamente insuflados, sin imágenes de condensación ni nódulos. Superficies pleurales y pericardio sin alteraciones. Corazón de tamaño normal. Grandes vasos mediastínicos de trayecto y calibre normales. Tronco de la arteria pulmonar mide 29 mm. Adenopatía en hilio pulmonar izquierdo de 17 mm. Adenopatía hiliar derecha que mide 10 mm. Numerosos linfonodos en mediastino supraaórticos, y cadena yugular baja izquierda, bilateral, que no superan los 10 mm. Esqueleto torácico sin lesiones traumáticas ni infiltrativas evidentes. Nódulos hipodensos, el de mayor tamaño en lóbulo tiroideo izquierdo que mide 16 mm.
IMPRESIÓN: Adenopatías mediastínicas , cervicales inferiores e hiliares que pueden estar en contexto de Sd. Linfoproliferativo. Nódulos tiroideos. Evaluar en forma dirigida.